Informe de TC de tórax

Hallazgos:
Corazón y grandes vasos mediastino de calibre y trayecto normal, no hay adenopatías hiliares y mediastínicas. Superficies pleurales, pericardio sin alteraciones. Tráquea y grandes bronquios permeables, parénquima pulmonar poco insuflados, atelectasias subsegmentarias bibasales, de aspecto hipoventilatorio. No observo área de condensación ni nódulos pulmonares sospechosos. No hay lesiones óseas traumáticas ni destructivas a nivel torácico.

Impresión:
Sin hallazgos de significado patológico.